Informe de TC de tórax

Descripción de hallazgos:
Árbol traqueo-bronquial principal permeable. Sin imágenes de condensación. Se observa aumento de atenuación tipo vidrio esmerilado asociado a leve retículo en regiones subpleurales de lóbulos inferiores, secundario a hipoventilación. Bandas atelectásicas subsegmentarias bibasales. Nódulo calcificado de 5 mm (imagen 66) en segmento superior lóbulo inferior derecho. Superficies pleurales y pericardio sin alteraciones. Corazón de tamaño aumentado. Aurícula izquierda aumentada de tamaño. Aorta con trayecto y calibre normal. Calcificaciones parietales en segmento ascendente, arco aórtico y ramas coronarias. Tronco de la arteria pulmonar de 39 mm. Resto de vasos mediastínicos de calibre y trayecto normal. Linfonodo prevascular de 5 mm (imagen 51) presente en examen previo. No se observan linfonodos mediastínicos aumentados de tamaño. Nódulo mamario derecho calcificado de 2 mm Esqueleto torácico con cambios degenerativos, aplastamiento cuerpo vertebral T12. Aparente foco de fractura en arco costal posterior de 10 costilla.

Impresión:
No se observan imágenes de condensación Cardiomegalia. Aumento calibre del tronco de la arteria pulmonar. Ateromatosis aórtica y de coronarias. Aplastamiento cuerpo vertebral de T12.